TC de tórax
Descripción de hallazgos: Árbol traqueo-bronquial principal permeable, con secreción mucosa en tráquea. Masa pulmonar en el segmento lateral del lóbulo medio (imagen 202) que mide 53 x 65 mm, que presenta realce con el medio de contraste y un centro de menor atenuación de 40 x 40 mm, de aspecto necrótico. Esta masa determina severa disminución del calibre de las estructuras broncovasculares centrales y se acompaña de engrosamiento septal liso hacia distal. Opacidad pulmonar focal asociada a dilatación bronquiolar en el segmento basal posterior del lóbulo inferior izquierdo, de aproximadamente 22 mm. Mínimo retículo subpleural en regiones anteriores de los lóbulos superiores, posiblemente post actínico. Leve enfisema pulmonar paraseptal. Superficies pleurales y pericardio sin alteraciones. Grandes vasos de trayecto y calibre normal. Calcificaciones parietales en la aorta. Corazón de tamaño normal. Linfonodos mediastínicos menores de 10 mm e hiliares derechos hasta 8 mm. Nódulo retrocrural derecho de baja densidad (menor de 20 UH) de aproximadamente 17 mm. Fractura por aplastamiento del tercio medio del cuerpo vertebral de T11. No se observa otras lesiones óseas traumáticas ni destructivas en el esqueleto torácico. Nódulos hepáticos de 6 y 8 mm con intenso realce con el medio de contraste, el mayor en el segmento II y otras pequeñas imágenes hipodensas, de aspecto quístico.
Impresión: Masa pulmonar de aspecto neoplásico en el lóbulo medio. Opacidad pulmonar focal en lóbulo inferior izquierdo, indeterminada. Nódulo retrocrural derecho de baja densidad, pudiera corresponder a cisterna linfática o a adenopatía. Ateromatosis aortica. Leve enfisema pulmonar. Lesiones nodulares hepáticas, que pueden corresponder a hemangiomas.